Tomografía computada de tórax

Descripción de hallazgos:
Árbol traqueo-bronquial principal permeable. No se observan imágenes de condensación. Atelectasia pasiva con bronquios permeables de los segmentos basales del lóbulo inferior izquierdo y bandas atelectásicas en el lóbulo superior izquierdo, en relación a derrame pleural izquierdo moderado a severo, de ubicación preferente sub pulmonar, sin evidencia de encapsulamiento en este estudio no contrastado. Cambios postquirúrgicos en el mediastino anterior. Pericardio levemente engrosado probablemente reactivo. Corazón de tamaño normal. Ateromatosis coronaria. Prótesis valvular mitral. Grandes vasos mediastínicos de trayecto y calibre normales. Ateromatosis aortica y de vasos supraaórticos. Linfonodo mediastínico de 10 mm de eje menor en el grupo paratraqueal inferior derecho, reactivo. Esqueleto torácico sin lesiones infiltrativas evidentes. Alambres de esternotomía continuos. Pigtail presenta extremo distal en seno costofrénico posterior. Marcapasos en región pectoral izquierda con electrodos continuos cuyos extremos distales se ubican en orejuela y ventrículo derecho.

Impresión diagnóstica:
Derrame pleural izquierdo moderado a severo, con pigtail posicionado en el especio pleural. Atelectasia pasiva secundaria a derrame pleural. Ateromatosis aortocoronaria.